Tomografía computada de tórax
Hallazgos: Aorta torácica permeable y de calibre conservado, sin imágenes parietales hiperdensas ni flap de disección. Troncos supraaórticos permeables. Los orígenes del tronco celíaco, arteria mesentérica superior y arterias renales también se encuentran permeables. Tronco de la arteria pulmonar de calibre normal. No se observa defectos de llene en la circulación arterial pulmonar que sugieran trombos. Corazón de tamaño conservado, con una relación VD-VI menor de uno. Linfonodos mediastínicos de tamaño normal. Tejido tímico en mediastino anterior. Vía aérea principal permeable. No se observa focos de condensación. Densidades nodulares centrolobulillares en lóbulo superior derecho y lóbulo medio, parcialmente confluentes, especialmente en el segmento anterior del lóbulo superior, la mayoría con distribución de “árbol en brote”. No se observa derrame pleural. Esqueleto torácico sin lesiones destructivas.
Impresión diagnóstica: Estudio angiográfico torácico dentro de límites normales. Signos de bronquiolitis infecciosa de lóbulo superior derecho y lóbulo medio.